Informe de TC de tórax
Hallazgos: Examen técnicamente adecuado, con buena opacificación de la arteria pulmonar y sus ramas. No se observan defectos de llene en el árbol arterial pulmonar compatibles con trombos. Tronco de la arteria pulmonar de 22 mm de diámetro. Cámaras cardiacas de tamaño conservado, con relación VD/VI < 1. Grandes vasos mediastínicos sin alteraciones. No se observan linfonodos mediastínicos aumentados de tamaño. Derrame pleural bilateral mayor a derecha, asociado a atelectasia de los segmentos basales de ambos lóbulos inferiores. Árbol traqueo-bronquial principal permeable. Pulmones adecuadamente insuflados, sin imágenes de nódulos. Fracturas oblícuas del aspecto posterolateral del noveno arco costal derecho no desplazada y aspecto posterior del décimo arco costal derecho, sin evidenciar desplazamiento significativo de fragmentos.Fracturas con cambios reparativos en el aspecto anterior del sexto arco costal izquierdo y aspecto lateral del noveno de este lado.
Impresión diagnóstica: Examen sin evidencias de tromboembolismo pulmonar. Derrame pleural bilateral mayor a derecha, asociado a atelectasia de los segmentos basales de ambos lóbulos inferiores. Fracturas costales bilaterales.